TC de tórax
Antecedentes clínicos: No disponibles en orden médica. Se compara con examen previo del 22 de noviembre 2017.
Hallazgos: Tráquea y bronquios principales permeables. En el parénquima pulmonar insuflado, no se identifica nódulos sospechosos (lóbulo inferior derecho colapsado). Atelectasia completa del lóbulo inferior derecho y parcial del lóbulo superior derecho y medio, secundario a extenso derrame pleural, que presenta densidad de agua y que desplaza las estructuras mediastínicas hacia la izquierda. No se observa derrame pleural izquierdo ni derrame pericárdico. Corazón de tamaño normal. Grandes vasos mediastínicos de calibre conservado. Leve ateromatosis aortocoronaria. En torno al esófago torácico distal se observa presencia de varices. No se observan linfonodos mediastínicos aumentados de tamaño Esqueleto torácico sin lesión traumática ni destructivas.
Impresión: Extenso derrame pleural derecho que determina atelectasias del lóbulo inferior derecho, medio y del lóbulo superior derecho, así como desplazamiento de mediastino hacia la izquierda. Varices esofágicas.